TC DE TÓRAX
HALLAZGOS: Árbol tráqueo-bronquial principal permeable. Contraste adecuado de la arteria pulmonar y sus ramas. Sin defectos de llene. Grandes vasos mediastínicos de trayecto y calibre normal. Relación cámara ventricular derecha e izquierda menor a 1. Derrame pleural laminar bilateral mayor a izquierda. Atelectasias bibasales con disminución del volumen del LII No se observa linfonodos mediastínicos aumentados de tamaño. Corazón de tamaño normal. Calcificaciones parietales de arco aortico y aorta descendente. Columna dorsal sin hallazgos patológicos significativos.
IMPRESIÓN: Examen negativo para TEP. Derrame pleural bilateral laminar. Atelectasias bibasales.